Informe de TC de tórax

Hallazgos:
Tráquea y bronquios permeables, de calibre conservado. No se observa dilatación bronquial. Parénquima pulmonar de estructura conservada, sin nódulos ni focos de condensación. Bandas lineales de aspecto residual en el lóbulo inferior derecho. Superficies pleurales normales. Grandes vasos de trayecto y calibre normal. Corazón de tamaño normal. Linfonodos mediastínicos sin alteraciones. Linfonodo paracardiaco con calcificación periférica.

Impresión:
Examen sin hallazgos significativos.